Informe de TC de tórax
Descripción de hallazgos: Vía aérea principal permeable. Se han resuelto los focos de condensación y la mayoría de las opacidades en vidrio esmerilado bilaterales, persistiendo tenue vidrio esmerilado parcheado y bandas pleuroparenquimatosas de distribución periférica, mayores hacia las bases. Persisten de similar tamaño los nódulos pulmonares visualizados en estudio de hace 6 meses. Los ubicados en el segmento basal anterior del LID miden entre 5 a 10 mm (imágenes 223, 227, 233 y 240) y otro en el segmento anterior del LSD mide 5 mm (imagen 196). Se ha hecho evidente un nódulo sólido de 5 mm en el segmento superior del LII (imagen 193). Leve enfisema pulmonar paraseptal y centrolobulillar. No se observa derrame pleural ni neumotórax. Corazón de tamaño normal, sin derrame pericárdico. Calcificaciones en arterias coronarias. Grandes vasos mediastínicos de calibre normal. Arteria subclavia derecha aberrante, como variante anatómica. No se identifican adenopatías mediastínicas. Esqueleto torácico sin lesiones infiltrativas evidentes ni traumáticas. Nódulo heterogéneo tiroideo derecho de 28 mm, con áreas hipodensas y calcificaciones. Moderado neumoperitoneo, probablemente en contexto postquirúrgico reciente.
Impresión: Nódulos pulmonares bilaterales de similar tamaño respecto a estudio previo, haciéndose evidente un nódulo pequeño en el lóbulo inferior izquierdo. Importante mejoría del compromiso pulmonar multifocal, concordante con la evolución de una neumonía por COVID-19. Enfisema pulmonar. Ateromatosis coronaria. Nódulo tiroideo derecho.